Tomografía computada de tórax
Descripción de hallazgos: Arbol tráqueo bronquial principal permeable. No se observan imágenes de condensación. Nódulos pulmonares bilaterales que varían de tamaño entre 1 y 7 mm. Superficies pleurales y pericardio sin alteraciones. Corazón de tamaño normal. Grandes vasos mediastínicos de trayecto y calibre normales. Linfonodos mediastínicos de hasta 6 mm. Esqueleto torácico sin lesiones destructivas. .
Impresión diagnóstica: Nódulos pulmonares bilaterales de naturaleza indeterminada, que pueden corresponder a implantes secundarios.